ANTECEDENTES CLÍNICOS:
Neoplasia de colon. Control puntos se compara con tomografía de agosto de 1018.

DESCRIPCIÓN DE HALLAZGOS:
Persisten los signos de una enfermedad de la vía aérea descritos previamente. No han aparecido focos de condensación ni nódulos sospechosos. Superficies pleurales normales. Aorta torácica y arteria pulmonar de calibre conservado. Corazón de tamaño normal. Linfonodos mediastínicos e hiliares de tamaño normal. Discreto aumento de tamaño de linfonodos paracardíacos. Hernia hiatal por deslizamiento. Esófago distendido y con líquido en su interior. Vía venosa en vena cava superior. Estructura ósea sin lesiones.

IMPRESIÓN:
Examen sin cambios significativos al comparar con estudio previo. No se observan hallazgos sugerentes de diseminación en el tórax.